TC de tórax

Hallazgos:
Árbol traqueo-bronquial principal permeable. No se observa imágenes de condensación ni nódulos sospechosos. Nódulos calcificados bilaterales, benignos. Superficies pleurales y pericardio sin alteraciones. Corazón de tamaño normal. Grandes vasos mediastínicos de trayecto y calibre normales. Ateromatosis parcialmente calcificada del arco aórtico y aorta descendente. No se observa adenopatías mediastínicas, hiliares ni axilares. Nódulo tiroideo hipodenso derecho de 7 mm. Esqueleto torácico sin lesiones traumáticas ni infiltrativas evidentes. Lesión osteolítica de bordes escleróticos en el margen medial del cuarto arco costal anterior derecho, de aspecto no agresivo y sin cambios. Pequeña hernia hiatal por deslizamiento. Calcificación irregular en el lecho vesicular, múltiples divertículos de colon y quiste renal izquierdo de aspecto simple, sin cambios.

Impresión:
Sin evidencia de diseminación torácica. Pequeño nódulo tiroideo derecho. Hernia hiatal. Ateromatosis aórtica.